Informe de TC de tórax
Hallazgos: Nódulos cavitados en segmentos apical y posterior del LSD y foco de condensación cavitado en segmento superior del LID. Opacidades en vidrio esmerilado y nódulos centrolobulillares en configuración en árbol en brote de predominio en ambos lobulos superiores. Árbol tráqueo-bronquial principal permeable. Grandes vasos mediastínicos de trayecto y calibre normal. No se observa derrames pleural, ni pericardico. Linfonodo paratraqueal inferior de 8 mm., no se observa linfonodos mediastínicos de tamaño mayor a 10 mm. Corazón de tamaño normal.
Impresión diagnóstica: Los hallazgos descritos son compatibles con infección pulmonar por hongos, el diagnostico diferencial incluye TBC.